TC de tórax
Descripción de hallazgos: Examen técnicamente adecuado, con buena opacificación de la arteria pulmonar y sus ramas. No se observa defectos de llene el árbol arterial pulmonar compatible con trombos. Dilatación del tronco de la arteria pulmonar, mide 38 mm de diámetro. Cámaras cardiacas derechas, aumentadas de tamaño, con una relación VD / VI mayor de 1. Leve aumento de grosor de las paredes del VD. Derrame pericárdico de moderada cuantía. Dilatación de la vena cava inferior y las venas hepáticas. Aorta torácica permeable y de calibre normal. No se observa derrame pleural. No se observa linfonodos mediastínicos aumentados de tamaño. Árbol tráqueo bronquial principal permeable. Opacidades en vidrio esmerilado bilaterales, con distribución en parche y predominio en los lóbulos superiores, especialmente a izquierda. No se identifica focos de condensación. Nódulo pulmonar sólido en el segmento basal posterior derecho de 5 mm (Imagen 187) y en el segmento lingular superior de 4 mm (Imagen 141). Esqueleto torácico sin lesiones traumáticas ni infiltrativas evidentes. Imagen hipodensa de aspecto quístico en el segmento II - IV A hepáticos, de 11 mm.
Impresión: Signos de hipertensión pulmonar. No se evidencia signos de tromboembolismo pulmonar agudo ni crónico. Vidrio esmerilado bilateral, que puede ser de origen inflamatorio o estar en contexto de hipertensión pulmonar. Moderado derrame pericárdico. Pequeños nódulos pulmonares bilaterales de naturaleza indeterminada. Lesión focal hepática, de aspecto quístico.